Informe de TC de tórax

Hallazgos:
Examen técnicamente adecuado, con buena opacificación de la arteria pulmonar y sus ramas. Defecto de llene total con dilatación de la arteria para el segmento posterior del lóbulo inferior derecho con extensión a la arteria subsegementaria. No se observa otros defectos de llene en el árbol arterial pulmonar. El tronco de la arteria pulmonar mide 18 mm de diámetro. Cámaras cardíacas de tamaño conservado, con relación VD/VI menor a 1. Calcificaciones parietales aórticas. Superficies pleurales y pericardio sin alteraciones. No se observa focos de condensación ni nódulos sospechosos. Bandas atelectásicas basales posteriores izquierdas. Cambios degenerativos dorsales. En esqueleto torácico no se observan lesiones óseas traumáticas ni destructivas.

Impresión:
Tromboembolismo pulmonar agudo segmentario para el lóbulo inferior derecho, sin signos de sobrecarga ventricular derecha. Ateromatosis aórtica.